Descripción de hallazgos:
Árbol traqueo bronquial principal permeable. Persisten los múltiples nódulos pulmonares bilaterales sin cambios significativos en su tamaño. No han aparecido nuevas lesiones. No se observan focos de condensación. No se observa derrame pleural Corazón de tamaño normal. Pericardio sin alteraciones. Grandes vasos mediastínicos de calibre y trayecto conservado. Ateromatosis aórtica. Reservorio de quimioterapia subcutáneo derecho con cateter venoso yugular ipsilateral con extremo distal insinuado en aurícula derecha. No se observan linfonodos mediastínicos aumentados de tamaño. Pequeña hernia hiatal por deslizamiento. Hernia diafragmática posterior derecha con contenido de tejido adiposo. Masa cervical inferior izquierda sin cambios en su tamaño. Tiroides levemente aumentada de tamaño, con algunas lesiones nodulares, sin cambios significativos con respecto a estudio previo. Estabilidad de las lesiones escleróticas en cuerpos vertebrales de C7 y L1. No se observan otras lesiones agresivas del esqueleto toráxico.

Impresión:
Control de Ca ovárico con estabilidad de las lesiones nodulares pulmonares bilaterales. Masa cervical izquierda sin cambios significativos. Lesiones escleróticas vertebrales estables. Resto de examen sin cambios significativos para consignar.